TC DE TÓRAX

DESCRIPCIÓN DE HALLAZGOS:
Derrame pericárdico de moderada cuantía con densidad de 60 UH (hematico) asociado a infiltración por bandas de material hematico del mediastino, no presentes en estudio previo. Corazón de tamaño normal sin colapso de cavidades. Persiste imagen de defecto de llene lineales no oclusivos en las arterias pulmonares para los segmentos basal posterior del LID y lingular, compatibles con material organizado residual de TEP. El tronco de la arteria pulmonar mide 27 mm. Aorta de calibra normal, con placas parcialmente calcificadas en segmento ascendente y arco. Catéter venoso yugular derecho con extremo distal en aurícula derecha. Árbol traqueo-bronquial principal permeable, con tubo endotraqueal. Atelectasia pasiva bilaterales en segmentos basales posteriores. Ha disminuido significamente la cuantía del derrame pleural derecho, tubo de drenaje pleural bien posicionado. El derrame pleural izquierdo ha aumentado levemente actualmente de moderada cuantía, no se evidencia signos de loculacion. No hay engrosamiento pleural No se observan linfonodos mediastínicos aumentados de tamaño. Esqueleto torácico sin lesiones. Glándula tiroides levemente aumentada de tamaño y con relace heterogéneo.

IMPRESIÓN DIAGNÓSTICA:
Derrame pericardico e infiltración de mediastino con material hematico, sin evidencia de sangrado activo al momento del estudio. Pequeñas imágenes lineales residuales de tromboembolismo pulmonar, sin imágenes nuevas y con significativa disminución respecto a TAC previo. Derrame pleural bilateral mayor a izquierda asociado a atelectasias bibasales Ateromatosis aortica